Hallazgos: Árbol traqueo bronquial principal permeable. Grandes vasos mediastínicos de trayecto y calibre normal. Placas de ateromatosis cálcica aórtica. Nódulo pulmonar de 3 mm en el segmento antero medial del lóbulo inferior izquierdo. Nódulo calcificado de 5 mm en el segmento antero medial del lóbulo inferior izquierdo. No se observa linfonodos mediastínicos aumentados de tamaño. No se observa derrame pleural ni neumotórax. Corazón de tamaño normal. No se observa derrame pericárdico. Nódulo tiroideo de 9 mm. Espondilosis dorsal.
Impresión diagnóstica: Nódulo pulmonar en el segmento anterior del lóbulo inferior izquierdo de características indeterminadaS. Nódulo pulmonar calcificado de características benignas. Nódulo tiroideo.